Descripción de hallazgos: Tráquea y bronquios principales permeables. Pulmones sin condensaciones. Nódulo de 3 mm en el segmento superior del lóbulo inferior izquierdo (imagen 118), sin cambios. Nódulo de 4 mm en el segmento basal posterior del lóbulo inferior izquierdo (imagen 168), sin cambios. No han aparecido otros nódulos. Leve enfisema pulmonar paraseptal. No se identifica engrosamiento ni derrame pleural. No se identifica linfonodos mediastínicos mayores de 10 mm. Nódulo calcificado epicárdico, sin cambios. Corazón de tamaño conservado. Calcificaciones en arterias coronarias. No hay representación de la vena yugular interna derecha y la vena braquiocefálica derecha es de pequeño calibre. La vena cava superior está permeable, aunque también disminuida de calibre, con paso del medio contraste hacia el sistema ácigos. Restantes vasos mediastínicos de trayecto y calibre conservado. Ateromatosis parcialmente calcificada del cayado aórtico y ascendente. Esqueleto torácico sin lesiones infiltrativas. Reservorio de quimioterapia en hemitórax anterior derecho, con extremo distal de catéter en vena cava superior.
Impresión: Pequeños nódulos pulmonares izquierdos, estables. Ateromatosis aortocoronaria. Signos de trombosis venosa crónica yugular interna y braquiocefálica derecha. Enfisema pulmonar leve.